TC DE TÓRAX

HALLAZGOS:
Árbol traqueobronquial principal permeable. Artefactos de movimiento en segmentos inferiores, en estas condiciones no se logra definir focos de condensación ni nódulos de aspecto sospechoso. Atelectasias bibasales. No se identifica derrame pleural ni pericárdico. Corazón de tamaño normal. Grandes vasos del mediastino de calibre normal, permeables. No se identifican adenopatías mediastínicas. Marcada osteopenia difusa destacando acuñamiento anterior de T5 de aspecto antiguo. Múltiples fracturas por insuficiencia, también de aspecto antiguo, en segmentos torácicos y tóraco-lumbares asociadas a aumento de la cifosis dorsal. Resalte de la cortical del manubrio esternal con aspecto de fractura versus artefacto por movimiento.

IMPRESIÓN:
Examen sin hallazgos cardiopulmonares significativos.